Informe de TC de tórax
Hallazgos: Artefacto por movimiento cardíaco. Adecuado contraste de arteria pulmonar y ramas principales. No se observa defectos de llene sugerentes de trombos. Tronco de la arteria pulmonar de calibre normal. Corazón de tamaño normal, con relación VD/VI menor de 1. No se observa adenopatías mediastínicas. No se observa derrame pleural. Vía aérea principal permeable. No se observa focos de condensación ni nódulos pulmonares sospechosos. Esqueleto torácico sin lesiones destructivas.
Impresión: Sin evidencias de tromboembolismo pulmonar.